Tomografía computada de tórax
Descripción de hallazgos: Examen técnicamente adecuado con suficiente cantidad de contraste a nivel del tronco de la arteria pulmonar y sus principales ramas. No se observan defectos de llene sugerente de tromboembolismo de del tronco de la arteria pulmonar ni de sus principales ramas. Arteria pulmonar de calibre normal, mide hasta 29 mm. Relación VD/VI normal, menor a 1. Aorta elongada con múltiples calcificaciones parietales. Corazón de tamaño aumentado. Leve derrame pericárdico. Derrame pleural bilateral, moderado a derecha y leve derecho izquierda. Atelectasia parcial de ambos lóbulos inferiores, de predominio derecha. Masa en el lóbulo superior derecho de 28 x 13 mm con calcificaciones gruesas en su interior. Nódulo sólido de 10 mm en el lóbulo superior derecho (imagen 72). No se observan adenopatías mediastínicas. Aplastamiento vertebral del cuerpo de una vértebra lumbar, probablemente L2.
Impresión: Examen sin evidencia tromboembolismo pulmonar. Masa con calcificaciones en el lóbulo superior derecho de aspecto secuelar, asociado a un nódulo sólido de 10 mm en el mismo lóbulo. Derrame pleural bilateral, moderada de líquido en la izquierda, asociada de atelectasia pasiva parcial de ambos lóbulos inferiores. Ateromatosis aórtica calcificada. Cardiomegalia con leve derrame pericárdico. Acuñamiento del primer cuerpo vertebral lumbar.